TC de tórax
Hallazgos: Árbol traqueobronquial principal permeable. Signos de lobectomía inferior izquierda. Respecto a examen previo han aumentado las áreas de vidrio esmerilado, las que ahora comprometen ambos campos pulmonares, más evidentes a derecha. Se mantienen los elementos de fibrosis descritos en examen previo. Foco condensación de escasa cuantía a derecha, en relación a la cisura menor. Arteria pulmonar aumentada de calibre mide 33mm a nivel del tronco. Aorta torácica de calibre conservado. Corazón de tamaño normal, sin signos de derrame pericárdico. Linfonodos mediastínicos, prevasculares, paratraqueales, subcarinales e hiliares derechos, de hasta 14mm. No hay evidencia de neumotórax.
Impresión: Enfermedad pulmonar intersticial difusa con elementos de fibrosis. En el presente examen han aumentado las imágenes en vidrio esmerilado con compromiso bilateral. Considerar posibilidad de infección por germen oportunista. Foco de condensación en lóbulo superior derecho. Signos de hipertensión pulmonar. Adenopatías mediastínicas e hiliares derechas.